Tomografía computada de tórax

Hallazgos:
Tráquea y bronquios principales permeables. Pulmones adecuadamente insuflados, sin imágenes de condensación ni nódulos sospechosos. Nódulo calcificado de 2 mm pericisural lingular inferior izquierdo (imagen 169). Superficies pleurales y pericardio sin alteraciones. No se observan linfonodos mediastínicos aumentados de tamaño. Grandes vasos mediastínicos de trayecto y calibre normales. Corazón de tamaño normal. Esqueleto torácico sin lesiones traumáticas ni infiltrativas evidentes. Esófago distendido con contenido hidroaéreo. Nódulo tiroideo izquierdo de 6 mm. Hernias diafragmáticas posteriores con contenido adiposo.

Impresión diagnóstica:
Examen sin hallazgos sugerentes de diseminación en el tórax. Pequeño nódulo tiroideo.